Informe de TC de tórax

Hallazgos:
Aorta torácica, troncos arteriales supra aorticos y arteria pulmonar de calibre normales y permeables. La aorta ascendente mide 3 cm. y la descendente 2,5 cm. No se ve flap de diseccion ni hematoma mural. Numerosas placas de ateroma en aorta torácica y su porción intraabdominal, sin evidencia de ulceración, no determinan estenosis critica de lumen. Se logra adecuado contraste a nivel de arteria pulmonar y sus ramas segmentarias. No se identifica defectos de llene endoluminales compatibles con trombos. Arteria pulmonar de calibre normal, mide hasta 20 mm de diámetro máximo. La relación ventrículo derecho - ventrículo izquierdo es algo menor a 1, sin desviación del tabique interventricular. Corazón de tamaño normal, sin derrame pericardico. Árbol tráqueo-bronquial principal de calibre normal y permeable. Pulmones hipoinsuflados. Patrón reticular subpleural de predominio bibasal, asociado a áreas de engrosamiento septal , escasa panalización y bronquiectasias por traccion. No hay derrame pleural ni neumotórax. Adenopatia aortopulmonar de 11 mm. Contenido hiperdenso vesicular sugerente de colelitiasis. Nódulo de 10 mm. hipodenso suprarenal izquierdo.

Impresión:
Examen negativo para disección aórtica. Ateromatosis calcica de aorta. Colelitiasis. Adenoma suprarenal izquierdo.